TC de tórax

Descripción de hallazgos:
Árbol tráqueo-bronquial principal permeable. Grandes vasos mediastínicos de trayecto y calibre normal. Pulmones bien insuflados, sin condensación. Pequeños nódulos de 3 mm en segmento ápicoposterior del lóbulo superior izquierdo, de 2 mm en el segmento basal lateral del lóbulo inferior izquierdo y de 3 mm en el segmento anterior del lóbulo superior derecho No se observa derrame pleural, ni neumotórax. No se observa linfonodos mediastínicos aumentados de tamaño. Pequeña imagen nodular de base de implantación pleural de 3 mm de diámetro Corazón de tamaño normal. Calcificaciones aórticas parietales y de arterias coronarias Fracturas no desplazadas de arco anterior de 5ta y 6ta costilla derecha y 6ta y 7ma costillas izquierdas. Sonda marcapasos en hemitorax izquierdo con electrodos en seno coronario y en ventrículo derecho Pequeña hernia hiatal.

Impresión:
Fracturas costales múltiples bilaterales. Nódulos pulmonares bilaterales de naturaleza indeterminada. Ateromatosis calcica de aorta toráxica y arterias coronarias. Hernia hiatal.